INFORME DE TC DE TÓRAX
DESCRIPCIÓN DE HALLAZGOS: Examen técnicamente adecuado, con buena opacificación de la arteria pulmonar y sus ramas. No se observan defectos de llene en el árbol arterial pulmonar compatibles con trombos. Tronco de la arteria pulmonar de 24 mm de diámetro. Cámaras cardiacas de tamaño conservado, con relación VD/VI < 1. Placas ateromatosis coronarias. Grandes vasos mediastínico sin alteraciones. Placas de ateroma calcificadas aorticas No se observan linfonodos mediastínico aumentados de tamaño. Linfonodo subaortico de 6 mm Superficie sin alteraciones. Leve derrame pleural izquierdo. No se observa neumotórax. Árbol traqueo-bronquial principal permeable. Condensación basal izquierda. Bandas de atelectasia subsegmentarias LSI. Fracturas no desplazadas 7°, 8° y con leve desplazamiento la 9° y 10° del arco posterior izquierdo. Nódulo calcificado el lóbulo tiroideo izquierdo, de 7 mm. Vesícula moderadamente, distendida con contenido denso.
IMPRESIÓN DIAGNÓSTICA: Examen sin evidencias de tromboembolismo pulmonar Leve derrame pleural izquierdo asociado a condensación basal izquierda. Fracturas costales izquierdas según lo descrito Ateromatosis aortica y coronaria. Contenido denso vesicular, se recomienda estudio dirigido con ecografía Nódulo tiroideo izquierdo